INFORME DE TC DE TÓRAX
ANTECEDENTES: Enfermedad pulmonar difusa. No se cuenta con exámenes previos.
HALLAZGOS: Vía aérea principal permeable. Tapones mucosos en los bronquios del segmento basal lateral del lóbulo inferior derecho. No se observa focos de condensación. Pequeños nódulos pulmonares de distribución centrolobulillar, algunos con disposición en "árbol en brote" en el segmento basal lateral del lóbulo inferior derecho. Bronquiolectasias por tracción de distribución periférica, con leve predominio basal, asociadas a escaso retículo, sin panalización. Leve enfisema pulmonar paraseptal. No se observa derrame pleural. Grandes vasos mediastínicos permeables y de calibre normal. Placas de ateroma hipodensas de la aorta descendente. Corazón de tamaño normal, no se observa derrame pericárdico. Linfonodos mediastínicos menores de 10 mm. Esqueleto torácico sin lesiones traumáticas o infiltrativas. Pequeña hernia hiatal por deslizamiento. Quiste exofítico renal izquierdo de 26 mm.
IMPRESIÓN DIAGNÓSTICA: Signos enfermedad pulmonar difusa con elementos de fibrosis, con patrón de posible UIP. Signos de bronquiolitis infecciosa del lóbulo inferior derecho. Leve enfisema pulmonar. Pequeña hernia hiatal. Ateromatosis aórtica.